TC de tórax

Hallazgos:
Tráquea y bronquios principales permeables. Derrame pleural derecho masivo de densidad líquida, que determina atelectasia completa pulmonar y leve desplazamiento del mediastino hacia contralateral. El realce del parénquima atelectasiado impresiona homogéneo, sin focos de hipodensidad. En este estudio no identifico engrosamientos nodulares de las hojas pleurales. Asocia colapso de bronquios segmentarios para los lóbulos superior derecho, lóbulo medio y de algunos segmentos del lóbulo inferior derecho, posiblemente secundarios al derrame. Drenaje tipo pigtail en cavidad pleural derecha. No observo focos de condensación ni nódulos sospechosos en pulmón izquierdo. Atelectasias subsegmentarias en base izquierda. Leve derrame pleural izquierdo, con densidad líquida y sin signos de loculación. Corazón de tamaño normal. Leve derrame pericárdico. Grandes vasos mediastínicos de calibre conservado. Tronco de la arteria pulmonar mide 25 mm. No identifico adenopatías mediastínicas. Esqueleto torácico sin lesiones agresivas evidentes.

Impresión:
Derrame pleural derecho masivo con atelectasia completa pulmonar y leve desplazamiento del mediastino hacia contralateral. Leve derrame pleural izquierdo y pericárdico.